HALLAZGOS: Examen técnicamente adecuado, con buena opacificación de la arteria pulmonar y sus ramas. No se observan defectos de llene en el árbol arterial pulmonar compatibles con trombos. Tronco de la arteria pulmonar de 23 mm de diámetro. Se ha instalado prótesis valvular aórtica y de aorta ascendente. Líquido y escasa cantidad de gas periprotésico, sin captación de contraste periférico. Leve derrame pericárdico y neumopericardio, en contexto post quirúrgico. Pequeña colección retroesternal de 17 mm de grosor. Ateromatosis cálcica de aorta descendente sin cambios Persiste aumento de tamaño del corazón en relación al VI. Relación VD/VI < 1. Vía aérea principal permeable. Derrame pleural leve bilateral. Atelectasias subsegmentarias bibasales. Adenopatías paratraqueales inferiores derechas y prevascular de hasta 13 mm . Alambres metálicas de esternotomía en línea media continuos. Electrodos de estimulación epicárdicos Esqueleto torácico con cambios postquirúrgicos en esternón. Sin lesiones óseas destructivas.
IMPRESIÓN: Examen sin evidencias de tromboembolismo pulmonar. Cambios quirúrgicos en el mediastino. Pequeña colección retroesternal y líquido periprotésico. Leve derrame pleural bilateral. Atelectasias basales bilaterales.